Informe de TC de tórax
Hallazgos: Vía aérea principal permeable. Dilatación bronquiolar focal en el segmento basal lateral del lóbulo inferior izquierdo, sin cambios. Sin imágenes de condensación. Leve enfisema pulmonar centroacinar. Resolución de la opacidad nodular alargada del segmento lateral del lóbulo medio. Nódulo de 3 mm en el segmento anterior del lóbulo superior izquierdo (imagen 133), sin cambios. No han aparecido otros nódulos pulmonares. Pequeños nódulos pulmonares calcificados bilaterales, benignos. No se observa derrame pleural. Corazón de tamaño normal. Calcificaciones coronarias. No se observa derrame pericárdico. Grandes vasos mediastínicos permeables y de calibre normal. Reservorio de quimioterapia subcutáneo pectoral izquierdo con extremo del catéter en vena cava superior. No se identifican adenopatías mediastínicas, hiliares ni axilares. No se observa lesiones óseas infiltrativas evidentes ni traumáticas.
Impresión: Resolución de la opacidad nodular del lóbulo medio. Enfisema pulmonar. Ateromatosis coronaria.